Tomografía computada de tórax
Descripción de hallazgos: Árbol traqueo-bronquial principal permeable. Múltiples opacidades en vidrio esmerilado asociadas a engrosamientos septal liso, con tenue aspecto "en empedrado", de distribución predominantemente periférica, con compromiso de ambos lóbulos inferiores, lóbulo superior derecho y língula. Superficies pleurales y pericardio sin alteraciones. Corazón de tamaño normal. Ateromatosis coronaria y calcificaciones en el plano valvular aórtico. El tronco de la arteria pulmonar mide 32 mm de diámetro y la aorta ascendente 45 mm en este estudio no gatillado. Restantes vasos mediastínicos de trayecto y calibre habitual. Ateromatosis calcificada de vasos supraaórticos y aorta. No se observan linfonodos mediastínicos aumentados de tamaño. Esqueleto torácico sin lesiones de aspecto agresivo. Marcados cambios degenerativos de la columna cérvico - dorso - lumbar. Signos de daño hepático crónico con esteatosis. Divertículos de colon descendente y transverso, no complicados. Vesicula biliar con calculos de paredes finas .
Impresión: Hallazgos altamente sugerentes de neumonía por COVID 19. Dilatación del tronco de la arteria pulmonar y aorta ascendente. Ateromatosis aortocoronaria y de vasos supraaórticos. Daño hepático crónico con esteatosis. Divertículos de colon, no complicados. Colelitiasis.